Informe de TC de tórax
Hallazgos: Árbol tráqueo-bronquial principal permeable. Opacidad en vidrio esmerilado en el segmento anterior del lóbulo superior derecho de 21 mm aprox. Pequeños granulomas calcificados bilaterales. En el segmento basal posterior del lóbulo inferior derecho se observa un nódulo sólido de 17 mm, con calcificaciones gruesas y excéntricas en su interior, de contornos lisos, en contacto con la superficie pleural En la língula se observa un nódulo en contacto con la superficie pleural, que casi completamente calcificado, de 10 mm. No se observa derrame pleural. Engrosamiento irregular de la pleura hacía anterior, en relación al LSD, que contacta con la superficie los cartílagos costales, que se extiende hacia el espacio intercostal. No presenta calcificaciones en su espesor. Pequeño engrosamiento pleural basal posterior derecho. Corazón de tamaño normal. Grandes vasos mediastínicos de calibre y trayecto conservado. Linfonodos paratraqueales derechos y cervicales izquierdos levemente aumentados de tamaño. Esqueleto torácico sin lesiones óseas traumáticas ni infiltrativas evidentes.
Impresión: Nódulos pleurales, de aspecto no agresivo. Engrosamiento irregular de la pleura en el hemitórax derecho hacia anterior que plantea la posibilidad de un compromiso secundario de su enfermedad de base. Opacidad en vidrio esmerilado en el lóbulo superior derecho de aspecto inespecífico. Enfisema leve. Ateromatosis aórtica.